Tomografía computada de tórax
Hallazgos: Árbol traqueo bronquial principal permeable. Enfisema paraseptal hacia ambos lóbulos superiores. Se observa retículo, de distribución subpleural, más evidente hacia ambas bases pulmonares y algunas de imágenes de dilatación bronquiolar periférica. No se observan focos de condensación. Engrosamientos pleurales apicales bilaterales. Opacidad nodular de 8.5 mm (imagen 158), inespecífica. Se observan también algunas dilataciones focales de la vía aérea, en língula. No se observa derrame pleural. Corazón de tamaño normal. Pericardio sin alteraciones. Grandes vasos mediastínicos de trayecto y calibre conservado. No se observan linfonodos mayores a 10 mm. Esqueleto óseo torácico sin evidencias de lesiones óseas traumáticas ni destructivas.
Impresión: Enfisema pulmonar. Signos de enfermedad pulmonar intersticial inicial.